Informe de TC de tórax

Descripción de hallazgos:
Raíz aórtica de calibre normal (37 mm en porción sinusal). Aorta ascendente no muestra alteraciones parietales mide 35 mm. Arco aórtico de calibre normal, origen conjunto de arteria innominada y carótida izquierda que se ven permeables sin disección ni otras alteraciones parietales. Puente carótido subclavia izquierdo ampliamente permeable. Oclusión subtotal del origen de arteria subclavia izquierda con un fino trayecto de flujo filiforme anterógrado, buena representación de la subclavia izquierda distal. Endoprótesis desde el arco aórtico, medio a tercio proximal de la aorta descendente torácica, con elementos indemnes y sin evidencia de filtración en el lumen excluido, en el sitio de anclaje distal se observa aposición incompleta de los elementos de la prótesis a la pared aórtica, y existe extenso sitio de entrada primario inmediatamente distal a la prótesis, donde existen dilatación del lumen aórtico que alcanza 44 mm. Disección residual del extremo distal de la prótesis en la aorta torácica descendente media, hasta ilíaca izquierda. El falso lumen se observa completamente permeable, que existe moderada compresión del lumen verdadero a nivel de unión toracoabdominal. Resto sin cambios. No se observa derrames pleural ni pericárdico. La distancia desde extremo distal de la prótesis hasta la emergencia del tronco celíaco es de aproximadamente 15 cm. La aorta inmediatamente craneal al tronco celíaco tiene un diámetro de 35 mm.

Impresión:
Control de endoprótesis de la aorta torácica, muestra aposición incompleta del anclaje distal, sitio de entrada primario inmediatamente distal a la prótesis, y disección residual según lo descrito.